TC de tórax
Hallazgos: Vía aérea principal permeable. No se observan imágenes de condensación ni aparición de nódulos sospechosos. Pequeños nódulos calcificados bilaterales benignos, sin cambios. Bandas atelectásicas en el LID. No se observa derrame pleural ni pericárdico. Corazón de tamaño normal. Grandes vasos mediastínicos permeables, de trayecto y calibre normales. El tronco de la arteria pulmonar mide 28 mm. No se identifican linfonodos mediastínicos aumentados de tamaño. No se observan lesiones óseas de aspecto agresivo. Se instalado un catéter venoso derecho de inserción periférica, con extremo distal en vena cava superior.
Impresión diagnóstica: Atelectasias subsegmentarias del LID. Resto del estudio sin cambios significativos.